Hallazgos: Cambios postquirúrgicos de metastasectomía del lóbulo superior derecho y lóbulo medio, y cambios secundarios a radioterapia. Atelectasia completa del lóbulo inferior derecho, con escaso derrame pleural adyacente. No se identifican lesiones endobronquiales evidentes ni nódulos sospechosos en la imagen de partes blandas retráctil del hilio y del aspecto superior del lóbulo inferior derecho, visualizada en estudio previo. Pulmones sin imágenes de condensación. Se ha hecho evidente un nódulo sólido de 4 mm en el lóbulo medio (imagen 203) que correspondía a una tenue opacidad nodular en el estudio anterior. Pequeñas opacidades nodulares centrolobulillares en vidrio esmerilado bilaterales, de similar extensión. Cavidades cardíacas izquierdas prominentes, especialmente la aurícula. Pericardio sin alteraciones. Grandes vasos mediastínicos de trayecto y calibre normales. Leve ateromatosis aórtica calcificada. Leve dilatación de arterias bronquiales derechas, sin cambios. No se observan linfonodos mediastínicos aumentados de tamaño. Esqueleto torácico sin lesiones infiltrativas. Hemangioma en el cuerpo de T3. Espondilosis y osteocondrosis dorsal. Lesión de estirpe lipomatosa intermuscular en la región dorsal alta derecha, sin cambios. Nódulo tiroideo derecho, sin cambios.
Impresión: Atelectasia completa del lóbulo inferior derecho. Pudiese estar en contexto de los cambios actínicos de la región hiliar y del lóbulo inferior derecho. Nódulo pulmonar derecho indeterminado que era una tenue opacidad en el estudio anterior. Escaso derrame pleural derecho. Resto del estudio sin variaciones significativas.